INFORME DE TC DE TÓRAX

DESCRIPCIÓN DE HALLAZGOS:
Artefacto por movimiento respiratorio, especialmente en las bases. Adecuado contraste de la arteria pulmonar y sus ramas. Defecto de llenado central lineal y dilatación en ramas para los segmentos basal lateral y basal posterior del lóbulo inferior derecho. Tronco arterial pulmonar de 30 mm, sin embargo, hay dilatación de las ramas principales y cambio de calibre brusco hacia la periferia. Aorta permeable de calibre normal, con placas de ateroma parcialmente calcificadas parietales. Tiroides aumentada de tamaño, con nódulo hipodenso en el lóbulo izquierdo. No se observaron adenopatías. Líquido pleural laminar bilateral. Ascenso de la cúpula frénica izquierda. Vía aérea principal permeable, secreciones en bronquio fuente izquierdo. Dilatación bronquial cilíndrica difusa bilateral, de predominio en las bases. Vidrio esmerilado bilateral extenso difuso, principalmente peribroncovascular, asociado a engrosamiento septal, con un patrón en "empedrado", se acompaña de pequeños focos de condensación peribroncovasculares y periféricos en los lóbulos superiores, segmento medial del lóbulo medio y lóbulo inferior derecho y a extensa condensación del lóbulo inferior izquierdo. Signos de disminución de volumen de lóbulo medio y lóbulo inferior izquierdo. Trazas de enfisema centroacinar. Sin lesiones óseas de carácter agresivo. Nódulos hipodensos renales izquierdos de aspecto quístico.

IMPRESIÓN:
Tromboembolismo pulmonar segmentario del lóbulo inferior derecho de aspecto agudo, sin signos de sobrecarga ventricular derecha. Neumonía multifocal con patrón inespecífico para covid 19, por lo que se debe considerar éste y otros diagnósticos diferenciales. Bronquiectasias bilaterales. Ateromatosis aórtica. Bocio nodular.